Hallazgos:
Árbol tráqueo-bronquial principal permeable. Grandes vasos mediastínicos de trayecto y calibre normales. Aorta ascendente mide 27mm, y su porción descendente alcanza los 24 mm. El tronco de la arteria pulmonar mide 25 mm. Calcificaciones parietales en arco aórtico. No se observan imágenes de condensación ni nódulos. Bandas atelectásicas subsegmentarias en ambos lóbulos inferiores. No se observa derrame pleural. No se observa linfonodos mediastínicos aumentados de tamaño. Corazón de tamaño normal.

Impresión diagnóstica:
Bandas atelectásicas subsegmentarias. Ateromatosis aórtica.